Tomografía computada de tórax
Antecedentes clínicos: Ca de colon etapa IV en QT. Se dispone de tomografía computada del 5 septiembre del 2018 para comparar.
Hallazgos: Tráquea y bronquios de calibre normal, permeables. Persiste nódulo sólido en lóbulo inferior izquierdo de 6 mm, sin cambio de tamaño. No se han agregado nuevas lesiones nodulares pulmonares ni áreas de condensación. Superficies pleurales lisas. Corazón de tamaño normal. Arteria pulmonar de calibre conservado. Ateromatosis aortocoronaria sin variación. Catéter de quimioterapia yugular derecho con extremo distal en vena cava superior. No se han agregado lesiones óseas destructivas. Fusión de cuerpos vertebrales cervicales bajos.
Impresión: Nódulo pulmonar en lóbulo inferior izquierdo que no ha variado de tamaño. Resto sin variación.